Informe de TC de tórax

Hallazgos:
Árbol tráqueo-bronquial principal permeable. Grandes vasos mediastínicos de trayecto normal. El tronco de la arteria pulmonar mide 32 mm, la aorta ascendente 37 mm y la descendente 29 mm. Pulmones bien insuflados, sin imágenes de condensación. Los nódulos pulmonares descritos en el examen previo, no presentan cambios en número ni tamaño. Nódulo de 5mm en el segmento basal anteromedial del LII, otro de 3mm en el segmento superior del LID y uno de 2 mm en el segmento basal lateral del LID. No se observa derrame pleural ni pericárdico. . No se observa linfonodos mediastínicos aumentados de tamaño. Corazón de tamaño normal. Placas ateromatosas calcificadas en arterias coronarias y aorta. Esqueleto óseo sin alteraciones. Esófago torácico moderadamente dilatado y con contenido liquido.

Impresión:
Nódulos pulmonares sin cambios respecto a examen previo. Ateromatosis calcificada aortica y coronaria.